HALLAZGOS:
Árbol traqueo-bronquial principal permeable. No se observa imágenes de condensación. Nódulo sólido de 3 mm en el segmento basal posterior del lóbulo inferior derecho (imagen 227), sin cambios. No han aparecido otros nódulos. Superficies pleurales sin alteraciones. No se observa derrame pleural. Corazón de tamaño normal. Grandes vasos mediastínicos de trayecto y calibre conservados. No se observa linfonodos mediastínicos aumentados de tamaño. Hemangioma en el cuerpo vertebral de T7. No se observa lesiones óseas traumáticas ni infiltrativas Esófago moderadamente distendido con líquido en su interior.

IMPRESIÓN:
Nódulo pulmonar derecho sin cambios.